Hallazgos:
Árbol traqueo-bronquial principal permeable. Pulmones sin imágenes de condensación ni nódulos mayores de 4 mm. Pequeño nódulo calcificado en el segmento posterior del lóbulo superior derecho, benigno. Bandas parenquimatosas en el lóbulo superior derecho y la língula. Superficies pleurales y pericardio sin alteraciones. Corazón de tamaño normal. Calcificaciones en arterias coronarias. Grandes vasos mediastínicos de trayecto y calibre normales. Ateromatosis calcificada de la aorta. Linfonodos mediastínicos paratraqueales inferiores derechos, subaórticos y subcarinales de hasta 12 mm, algunos parcialmente calcificados. Linfonodo calcificado hiliar derecho, mide 10 mm. Esqueleto torácico sin lesiones infiltrativas evidentes. Posible secuela traumática del segundo arco costal anterior derecho. Tiroides aumentada de tamaño.

Impresión diagnóstica:
Linfoadenopatías mediastínicas e hiliares derechas. Ateromatosis aortica y coronaria. Bocio difuso.